Tomografía computada de tórax

Hallazgos:
Acentuado enfisema pulmonar. Las lesiones nodulares visualizadas en estudio anterior no presentan cambios. No han aparecido nuevas lesiones. Opacidad en banda de aspecto cicatricial derecha, también sin cambios. No se observa derrame pleural. Corazón y grandes vasos sin variaciones. No se observan adenopatías hiliares o mediastínicas. Hipertrofia de arterias bronquiales.

Impresión:
Examen sin cambios significativos al comparar con estudio previo.